Hallazgos: Traquea y bronquios principales permeables. Bronquiectasias bilaterales cilíndricas y engrosamiento difuso de paredes bronquiales asociados a impactación mucosa de la vía aérea distal En el segmento basal posterior del lóbulo inferior derecho se identifica pequeños focos de condensación asociados a nódulos centro lobulillares de distribución en lóbulo medio, con algunas imágenes de árbol en brote, compatibles con bronquiolitis a este nivel. Nódulo de 6 mm en el lóbulo medio. Nódulo de 6 mm en el segmento lateral del lóbulo inferior derecho. Nódulos de 5 y 6 mm en el segmento lateral y posterior del lóbulo inferior izquierdo. Nódulo de 6 mm en la língula. No se observa derrame pleural. Aorta de calibre habitual. No se observa linfonodos mediastínicos mayores de 10 mm de diámetro. Corazón de tamaño normal. No se observa derrame pericárdico.
Impresión: Pequeños focos de condensación asociados a nodulillos centro lobulillares basales derechos, compatibles con proceso infeccioso a este nivel. Bronquiectasias bilaterales. Nódulos pulmonares bilaterales de aspecto tomográfico indeterminado. Se sugiere control.